Tomografía computada de tórax
Descripción de hallazgos: Tráquea y bronquios principales permeables, de calibre normal. Persisten los nódulos pulmonares en el segmento apical el lóbulo superior y basal anterior del lóbulo inferior derecho, de hasta 5 mm, sin cambios (99, 184 y 264). No se identifica nuevos nódulos. No se observa condensación ni derrame pleural. No se observa linfonodos mediastínicos mayores de 10 mm. Corazón de tamaño normal. Sin derrame pericárdico. Disminución de calibre de la vena cava superior, alcanza un diámetro transverso mínimo de 5 mm, medido aproximadamente a la altura del tronco arteria pulmonar, está permeable. Restantes vasos mediastínicos de trayecto y calibre normal. Esqueleto torácico sin lesiones destructivas. Reservorio de quimioterapia pectoral derecho, con extremo de catéter en vena cava superior.
Impresión diagnóstica: Nódulos pulmonares derechos sin variación. Signos de estenosis de vena cava superior.